Descripción de hallazgos: Árbol tráqueo-bronquial principal permeable. Pulmones bien insuflados, sin imágenes de condensación. Pequeño nódulo subpleural pulmonar de 3 mm en segmento anterior del lóbulo superior izquierdo, sin cambios respecto a examen previo. No se observa derrame pleural. Grandes vasos mediastínicos de trayecto y calibre normal. No se observan linfonodos mediastínicos aumentados de tamaño. Corazón de tamaño normal.
Impresión: Pequeño nódulo pulmonar izquierdo, de naturaleza indeterminada, estable en tamaño.